TC de tórax
Descripción de hallazgos: Árbol tráqueo-bronquial principal permeable. Grandes vasos mediastínicos de trayecto y calibre normal. Derrame pleural derecho tabicado, con engrosamiento y realce de las hojas pleurales posterior al medio de contraste. Presenta varios lóculos, el mayor de 5 x 5 x 7 cm en el sector basal posterior, las que se asocian a atelectasia pasiva del parénquima pulmonar adyacente. . No se observa neumotórax. Adenopatías mediastínicas, uno de 10 mm en el espacio prevascular y al menos tres paracardíacas derechas, la mayor de 12 mm. Nódulo de 3 mm en el segmento apicoposterior del LSI y dos nódulos de 5 y 4 mm en el segmento superior del LII. Corazón de tamaño normal. Multiples lesiones ósea líticas, sugerentes de implantes secundarias. Pequeño engrosamiento pleural de 6 mm en la base anterior izquierda.
Impresión diagnóstica: Derrame pleural derecho loculado, con atelectasia secundaria del parénquima pulmonar Enfermedad metastásica ósea. Nodulos pulmonares de naturaleza indeterminada.